Tomografía computada de tórax

Hallazgos:
Tráquea y bronquios principales permeables. Dos nódulos en el segmento anterior del lóbulo superior derecho de 5 y 3 mm. Nódulo de 5 mm en el segmento superior del lóbulo inferior derecho Nódulo en vidrio esmerilado de 7 mm en el segmento basal posterior del lobulo inferior derecho. Nódulo de 4 mm en el segmento superior del lóbulo inferior izquierdo Nódulo calcificado de 5 mm de diámetro en el segmento ápico posterior izquierdo. Finas bandas atelectásicas en lóbulo inferior izquierdo. Linfonodo calcificado a nivel del espacio prevascular. Aumento de tamaño de las cámaras cardiacas izquierdas. Calcificaciones de arterias coronarias. Placas ateromatosas en el arco aortico.

Impresión diagnóstica:
Nódulos pulmonares bilaterales. Ateromatosis calcica aortica y coronaria.